Tomografía computada de tórax

Descripción de hallazgos:
Asa ascendida por vía retroesternal, de calibre conservado, sin áreas de estenosis ni colecciones, en su interior se encuentra una sonda, continua, no hay colecciones perianastómicas. En la región cervical fístula cutánea. En este estudio no se demostró paso de gas desde el asa hacia la fístula cutánea. Signos de esofagectomía, no hay adenopatías mediastínicas. Densa calcificación del arco y aorta descendente. Corazón de tamaño normal. Calcificación de la válvula mitral. Derrame pericárdico leve. Derrame pleural derecho de leve cuantía. Tráquea y bronquios centrales permeables. Foco de condensación aplanado del segmento anterior del lóbulo superior izquierdo. No observo nódulos sospechosos. Opacidades lineales bibasales. Mínimo derrame pleural derecho.

Impresión:
Control postquirúrgico, sin evidencias de colección actual. Leve derrame pleural derecho. Pequeños focos de consolidación de lóbulo superior izquierdo. Atelectasias bibasales.